Descripción de hallazgos:
Se obtuvo buena representación del territorio arterial pulmonar con la inyección de medio de contraste endovenoso, el tronco de la arteria pulmonar es de calibre normal, se evidencia dilatación de ramas intrapulmonares, sugerente de hipertensión pulmonar. Defecto de llene central de la rama subsegmentaria posterior en lóbulo superior izquierdo, no observo otros defectos de llene. Árbol traqueo bronquial principal permeable, el lumen del bronquio interlobar derecho se observa parcialmente ocupado por secreciones, y hay signos de impactación mucosa de bronquios subsegmentarios a derecha. Tubo traqueal bien posicionado. En el parénquima pulmonar se demuestra enfisema severo de distribución preferente centrolobulillar. Opacidades pulmonares parenquimatosas periféricas en lóbulo superior e inferior derechos, pueden corresponder a focos de condensación. Derrame pleural derecho bilateral, mayor a derecha. Aorta torácica de calibre normal, con placas ateromatosas a nivel de la raíz y el arco. Corazón de tamaño normal, aumento relativo del calibre del ventrículo derecho. No observo alteraciones pericárdicas. Sonda enteral por esófago torácico con extremo distal dirigido al abdomen.

Impresión:
Tromboembolismo de una rama subsegmentaria del lóbulo superior izquierdo. Signos de hipertensión pulmonar y sobrecarga del ventrículo derecho. Enfisema pulmonar severo, focos periféricos de relleno alveolar en lóbulo superior derecho. Ocupación parcial por secreciones de bronquio interlobar derecho.